Tomografía computada de tórax
Hallazgos: Tráquea y vía aérea principal permeable. Extensas áreas de opacidad pulmonar en vidrio esmerilado y retículo intralobulillar, tanto perihiliares como periféricas, de predominio medio y basal, bilaterales, con patrón en mosaico por atrapamiento aéreo. Dilatación bronquial y bronquiectasias por tracción bibasales. Adenopatía mediastinica paratraqueal inferior derecha de 15 mm. Arteria pulmonar dilatada (42 mm). El resto de los grandes vasos mediastínicos aparecen de calibre y recorrido normal. Aorta con calcificaciones parietales. Corazón de tamaño normal. Pericardio fino.
Impresión: Enfermedad pulomonar difusa fibrosante con patrón inconsistente con UIP. Su aspecto es sugerente de Neumonitis por Hipersensibilidad.